Antecedentes clínicos: Tumor laríngeo biopsiado. Traqueostomía.
Hallazgos: Tubo traqueal bien situado. La pared traqueal subglótica se observa levemente irregular, sin imágenes de rotura Tráquea y bronquios permeables. Atelectasias basales posteriores bilaterales. Leve neumotórax bilateral. Aorta torácica y arteria pulmonar de calibre conservado. Corazón de tamaño normal. No se observan adenopatías hiliares o mediastínicas. Linfonodos cervicales inferiores y axilares normales. Extenso neumomediastino y enfisema de la pared torácica y el cuello. La pared el esófago es de grosor normal. No se observan colecciones mediastínicas. Estructura ósea sin lesiones destructivas o infiltrativas